Informe de TC de tórax

Descripción de hallazgos:
Examen técnicamente adecuado, con buen opacificación de la arteria pulmonar y sus ramas. No se observa defectos de llene en árbol arterial pulmonar compatibles con trombos. Tronco de la arteria pulmonar mide 30 mm. de diámetro. Cámaras cardíacas de tamaño conservado, con relación VD/VI menor a 1. Leve cantidad de líquido pericárdico. Resto de grandes vasos mediastínicos de trayecto y calibre normal. Ateromatosis calcificada aorto-coronaria. No se observa linfonodos mediastínicos aumentados de tamaño. Superficies pleurales y pericardio sin alteraciones. Árbol tráqueo bronquial principal permeable. No se observa imágenes de condensación ni nódulos de aspecto sospechoso. Pequeño nódulo subsólido de 6 mm en el segmento apical del lóbulo superior derecho (imagen 68). Atelectasias subsegmentarias bibasales. Cambios degenerativos en columna dorsal.

Impresión:
Examen sin evidencias de tromboembolismo pulmonar. Ateromatosis calcificada aorto-coronaria. Pequeño nódulo subsólido del lóbulo superior derecho. Se sugiere controlar en 3 meses.